Descripción de hallazgos:
Foco periférico de consolidación de base pleural, de 17 mm en segmento lateral del lóbulo medio, marginado por vidrio esmerilado (imagen 193, serie 1). Dos nódulos sólidos de 7 mm en el aspecto lateral de la pleura de la cisura menor derecha (imagen 133, serie 1) y en la región subpleural del segmento basal lateral del lóbulo inferior izquierdo ( imagen 218, serie1). No se identifica derrame pleural ni neumotórax. Superficies pleurales y pericardio sin alteraciones. Corazón de tamaño normal. Grandes vasos mediastínicos de trayecto y calibre conservados. Ateromatosis parietal aórtica leve. No se observan adenopatías mediastínicas ni hiliares. Esqueleto torácico sin lesiones traumáticas ni infiltrativas evidentes. Espondilosis y osteocondrosis multisegmentaria dorsal. Foco de enostosis en 4° cuerpo vertebral. Incidentalmente se observa tiroides aumentada de tamaño, nodular.

Impresión diagnóstica:
Foco periférico de consolidación del lóbulo medio, y dos nódulos pulmonares de naturaleza indeterminada, se sugiere controlar con tomografía en 3-6 meses. Bocio nodular.